TC de tórax
Descripción de hallazgos: Examen técnicamente adecuado, con buena opacificación de la arteria pulmonar y sus ramas. No se observan defectos de llene en el árbol arterial pulmonar compatibles con trombos. Tronco de la arteria pulmonar de 24 mm de diámetro. Cámaras cardiacas de tamaño conservado, con relación VD/VI < 1. Grandes vasos mediastínicos sin alteraciones. Ateromatosis parietal calcica aortica. No se observan linfonodos mediastínicos aumentados de tamaño. Pequeños linfonodos calcificados hiliares derechos, inespecíficos. Pericardio sin alteraciones. Placas pleurales derechas calcificadas, la mayor mide 9 mm de diámetro mayor. Árbol traqueo-bronquial principal permeable. Pulmones adecuadamente insuflados, sin imágenes de condensación ni nódulos mayores a 3 mm. Esqueleto torácico sin lesiones.
Impresión diagnóstica: Examen sin evidencias de tromboembolismo pulmonar. Placas pelurales calcificadas a derecha. Correlacionar con antecedentes clinicos. Pequeños linfonodos calcificados hiliares derechos, inespecíficos.